INFORME DE TC DE TÓRAX
DESCRIPCIÓN DE HALLAZGOS: Árbol traqueo-bronquial principal permeable. Tubo endotraqueal a 32 mm de la carina. Grandes vasos mediastínicos de trayecto y calibre normales. El tronco de arteria pulmonar mide 29 mm. Focos de condensación-atelectásicos bibasales. No se identifican nódulos. Engrosamiento pleural del segmento apical del lóbulo superior derecho. Derrame pleural derecho. No se observa derrame pericárdico. Corazón de tamaño aumentado. No se observan linfonodos mediastínicos aumentados de tamaño. Hernia hiatal con ascenso gástrico a la cavidad torácica. Fracturas del cuerpo vertebral D3 y del primer y tercer arco posterior derecho. Incidentalmete se aprecia lóbulo tiroideo izquierdo aumentado de tamaño a expensas de un nódulo de 8 mm.
IMPRESIÓN DIAGNÓSTICA: Focos de condensación-atelectásicos bibasasles. Engrosamiento pleural apical derecho. Derrame pleural derecho. Hernia hiatal. Fracturas del cuerpo vertebral D3 y del segundo y cuarto arco posterior derecho. Nódulo tiroideo izquierdo, se sugiere estudio dirigido con ecografía.